Hallazgos:
Árbol traqueo-bronquial principal permeable. No se identifican imágenes de condensación. Pequeño nódulo de 2 mm en el segmento anterior de lóbulo superior derecho (imagen 109), otros dos pequeños nódulos uno de 3 mm en el segmento apical posterior y el otro de 4 mm en el segmento basal lateral del lóbulo inferior izquierdo (imagen 77 y 195) respectivamente). Bandas atelectásicas lineales subsegmentarias lingulares y bibasales. Corazón de tamaño normal. Superficies pleurales y pericardio sin alteraciones. Aumento de calibre de la arteria pulmonar, mide 32 mm. Aorta torácica trayecto y calibre normal. Placas parcialmente calcificadas del arco aórtico. No se identifican linfonodos mediastínicos aumentados de tamaño. Esqueleto torácico sin lesiones óseas traumáticas ni destructivas. Espondilosis dorsal multisegmentaria.

Impresión diagnóstica:
Pequeño nódulo pulmonar inespecífico. Aumento de calibre de la arteria pulmonar. Ateromatosis del arco aórtico.